TC de tórax
Descripción de hallazgos: Se confirma signos de un gran infarto de la pared anterior del ventrículo izquierdo, caracterizado por adelgazamiento, y dilatación aneurismática que compromete esta pared septal y también al apex, sin embargo no se encontró colecciones extracavitarias de medio de contraste, que sugieran rotura libre ni pseudo aneurisma. El pericardio muestra un derrame laminar, cuya densidad es cercana a la del agua, sin evidencias de hemipericardio actual. La vía aérea central se encuentra permeable. El parénquima pulmonar muestra extenso edema intersticial caracterizado por septos engrosados. Derrame pleural bilateral moderado, con atelectasia pasiva, segmentos posteriores de ambos lóbulos inferiores. Aorta torácica de calibre normal, sin evidencias de hematoma ni disección, extensas calcificaciones de arterias coronarias. Arteria pulmonar de calibre normal y permeable. Edema del tejido celular subcutáneo y tejido adiposo mediastínico. No hay neumotórax. En cortes abdominales se ve extensas calcificaciones de las ramas viscerales de la aorta abdominal, y aumento del espesor de las glándulas suprarrenales. Linfonodos aumentados de tamaño en la región paratraqueal inferior y subcarinal.
Impresión: Extenso infarto anteroseptoapical, con dilatación aneurismática en los segmentos comprometidos del ventrículo izquierdo, en este examen no se demostró evidencia de hemopericardio ni pseudo aneurisma de ventrículo izquierdo. Extenso edema pulmonar intersticial y de tejido adiposo subcutáneo. Derrame pleural bilateral. Adenopatías mediastínicas.